Hallazgos: Árbol traqueo-bronquial principal permeable. Pulmones sin imágenes de condensación ninódulos. Superficies pleurales y pericardio sin alteraciones. Corazón de tamaño normal. Grandes vasos mediastínicos de trayecto y calibre normales. No se observa linfonodos mediastínicos mayores de 10 mm. Cambios degenerativos en columna vertebral, resto del esqueleto torácico sin lesiones infiltrativas. Aumento de tamaño difuso de la glándula tiroides.
Impresión diagnóstica: Sin signos de diseminación secundaria. Bocio difuso.